Hallazgos:
Condensación de gran parte del lóbulo medio y el lóbulo inferior derecho y segmento posterior del lóbulo superior derecho, con broncograma aéreo. Moderado derrame pleural derecho tabicado, con engrosamiento pleural asociado. Leve derrame pleural izquierdo Condensación en segmentos basales posteriores del lóbulo inferior izquierdo y foco de vidrio esmerilado en el lóbulo superior izquierdo, peribronquial y periférico. Nódulo calcificado izquierdo de 6mm. Grandes vasos de trayecto y calibre conservado. Neumotorax derecho de leve cuantía. Corazón de tamaño normal.. Electrodos marcapasos. Linfonodos mediastínicos e hiliares levemente aumentados de tamaño, sin cambios con respecto a examen previo Tubo de traqueostomía bien posicionado.

Impresión:
Pequeño neumotorax. derecho Condensación pulmonar bilateral de mayor cuantía derecha con aspecto de neumonía, que impresiona de mayor extensión que en estudio previo Derrame pleural derecho tabicado Leve derrame pleural izquierdo.